Hallazgos: Tráquea y bronquios principales permeables. Pulmones de volumen adecuado, presentan opacidades reticulares irregulares periféricas y leve engrosamiento pleural en ambos lóbulos superiores. No se observa imágenes de condensación. Nódulo de 4 mm en el segmento basal posterior del lóbulo inferior derecho (imagen 78). Superficies pleurales y pericardio sin alteraciones. No se observa derrame pleural. Corazón de tamaño normal. Grandes vasos mediastínicos y troncos supraaórticos de calibre y trayecto normales. No se observa adenopatías mediastínicas ni hiliares. Cambios quirúrgicos en mama izquierda. Lesión esclerótica de 7 mm en el cuerpo vertebral de T11, de aspecto no agresivo, impresiona corresponder a foco de enostosis. No se observan lesiones traumáticas ni infiltrativas.
Impresión diagnóstica: Pequeño nódulo pulmonar del lóbulo inferior derecho de naturaleza indeterminada. Algunos cambios fibrosos pleuropulmonares en lóbulos superiores.